Descripción de hallazgos: Examen técnicamente adecuado, con buena opacificación de la arteria pulmonar y sus ramas. Defecto de llene central parcialmente oclusivo de la arteria pulmonar principal derecha con extensión a ramas lobares inferior y superior. Tronco de la arteria pulmonar de 23 mm de diámetro. Cámaras cardiacas de tamaño conservado, con relación VD/VI < 1. Resto de los grandes vasos mediastínicos sin alteraciones. No se observan linfonodos mediastínicos aumentados de tamaño. Superficies pleurales y pericardio sin alteraciones. Árbol traqueo-bronquial principal permeable. Algunas atelectasias lineales bibasales, no se observan imágenes de condensación ni nódulos. Esqueleto torácico sin lesiones. Espondilosis dorsal.
Impresión: Hallazgos compatibles con tromboembolismo pulmonar de la arteria principal derecha y extensión a ramas lobares. Sin dilatación del VD.